HALLAZGOS: Vía aérea traqueo bronquial permeable. Pulmones de arquitectura conservada, sin condensaciones. En LSI (imagen 113) nódulo de 2 mm, redondo, sin cambios al comparar con previo del año 2013. Superficies pleurales y pericárdicas sin alteraciones. No se observa derrame pleural. Corazón de tamaño normal. Grandes vasos mediastínicos de trayecto y calibre normales. El tronco de la arteria pulmonares mide 25 mm y la aorta ascendente 37 mm. No se observan linfonodos mediastínicos mayores a 10 mm. Esqueleto toracico sin lesiones destructivas. Cambios degenerativos en segmentos torácicos de columna.
IMPRESIÓN: Sin evidencias de diseminación de patología de base.